Tomografía computada de tórax
Descripción de hallazgos: Adecuado contraste de arteria pulmonar y ramas segmentarias. No se observan defectos de llene sugerentes de trombos. Arteria pulmonar de calibre normal, mide 20 mm a nivel del tronco. Cámaras cardiacas de tamaño normal, con relación VD/VI menor a 1. Aorta permeable y de calibre normal, con placas de ateroma parietales parcialmente calcificadas. Árbol tráqueo-bronquial principal permeable. Foco de condensación que compromete el lóbulo inferior derecho, especialmente los segmentos basales. Enfisema paraseptal en lóbulos superiores. Leve cantidad de derrame pleural derecho. No se observa linfonodos mediastínicos aumentados de tamaño.
Impresión diagnóstica: Examen sin evidencias de tromboembolismo pulmonar. Foco de condensación del lóbulo inferior derecho. Leve derrame pleural derecho. Ateromatosis cálcica aórtica.